TOMOGRAFÍA COMPUTADA DE TÓRAX
DESCRIPCIÓN DE HALLAZGOS: Árbol traqueo bronquial principal permeable. No se observa focos de condensación. Numerosos nódulos pulmonares de hasta 6 mm, bilaterales, de distribución al azar, no visibles en estudio previo, el mayor de ellos ubicado en el segmento anterior del lóbulo superior derecho de 6 mm (imagen 69). Bandas atelectásicas subsegmentarias bibasales. Derrame pleural leve derecho. Corazón de tamaño normal. No se observa derrame pericárdico. Grandes vasos mediastínicos de calibre y trayecto normales. Linfonodos paracardíacos derechos de hasta 7 mm. Esqueleto torácico sin lesiones infiltrativas ni traumáticas evidentes. Reservorio subcutáneo pectoral izquierdo con catéter con extremo distal en la vena cava superior.
IMPRESIÓN DIAGNÓSTICA: Nódulos pulmonares bilaterales, no visibles en estudio previo, compatibles con implantes secundarios. Derrame pleural derecho leve. Pequeñas adenopatías paracardíacas derechas.